Informe de TC de tórax
Hallazgos: Árbol traqueo-bronquial principal permeable. Pulmones adecuadamente insuflados, sin imágenes de condensación ni nódulos mayores de 4 mm. Escasas opacidades reticulares periféricas en LID, sin cambios. Superficies pleurales y pericardio sin alteraciones. Corazón y grandes vasos mediastínicos sin variaciones. No se observan linfonodos mediastínicos aumentados de tamaño. Resto sin cambios.
Impresión diagnóstica: Examen sin cambios significativos respecto al control.